Informe de TC de tórax

Hallazgos:
Vía aérea principal permeable. Los focos de relleno alveolar subpleurales vistos previamente prácticamente han desaparecido, persistiendo algunas pequeñas áreas de relleno alveolar en los segmentos basales de los lóbulos inferiores, mayoritariamente en su lugar se observa algunas bandas parenquimatosas. El vidrio esmerilado también ha disminuido significativamente, persistiendo un tenue vidrio perihiliar bilateral y periférico en el lóbulo superior izquierdo. No se observa bronquiolectasias por tracción ni panalización. Pequeño nódulo sólido de 4 mm en el segmento lateral del lóbulo medio, inespecífico (imagen 197), sin cambios. No se observa nódulos sospechosos. Corazón de tamaño normal. Grandes vasos mediastínicos de calibre y trayecto normales. Pericardio sin alteraciones. No se observa derrame pleural. No se observa linfonodos mediastínicos mayores de 10 mm. No se identifica lesiones óseas traumáticas ni destructivas en el esqueleto torácico.

Impresión diagnóstica:
Enfermedad pulmonar difusa, que, por sus características y evolución, impresiona corresponder a NSIP asociada a elementos residuales de neumonía organizada.